Hallazgos:
Árbol traqueo-bronquial principal permeable. Bronquiectasias cilíndricas en lóbulo medio y lóbulo inferior derecho, asociado a atrapamiento aéreo en espiración. Atelectasia cicatricial superior derecha, con bronquiectasia del bronquio residual del segmento anterior del lóbulo superior derecho. Fino patrón reticular subpleural difuso, asociado algunas bronquiectasias por tracción de distribución preferente periférica y en lóbulos inferiores, sin panalización. Pequeño foco de relleno alveolar en el segmento basal anterior derecho. No se observa derrame pleural Pericardio sin alteraciones. Corazón de tamaño normal. Aorta ascendente en su raíz mide 33, y en su porción infundibular mide 38mm. Aorta descendente mide 26mm. Aorta descendente tortuosa . Calcificaciones en válvula aórtica y coronarias. Ganglios calcificados en mediastino subcarinal e hilio pulmonar izquierdo. Fracturas en arcos costales posteriores derechos con signos de consolidación avanzada. Acuñamiento anterior y esclerosis de vértebras dorsales T8 y T11. Cambios degenerativos de la columna dorsal, que generan cambios fibróticos adyacentes a nivel pulmonar caracterizados por retículo

Impresión:
Bronquiectasias en lóbulo medio y lóbulo inferior derecho. Atelectasia cicatricial completa parcialmente calcificada del lóbulo superior derecho, asociado a ganglios mediastínicos e hiliares calcificados compatibles con enfermedad granulomatosa antigua. Discreto patrón reticular de predominio periférico que sugiere enfermedad intersticial, sin patrón característico de UIP. Fracturas flexo compresivas no recientes de cuerpos vertebrales dorsales.